Informe de TC de tórax

Hallazgos:
Artefacto de movimiento respiratorio. Vía aérea principal permeable, con tubo traqueal a 32 mm de la carina. Leve engrosamiento septal liso basal bilateral. Opacidad pulmonar peribroncovascular de 18 mm en el segmento anterior del LSI, que determina retracción pleuroparenquimatosa, sin cambios significativos. Atelectasia parcial de ambos lóbulos inferiores. Bandas parenquimatosas bibasales. Leve derrame pleural bilateral, de similar cuantía. Corazón de tamaño aumentado, con dilatación biauricular. No se observa derrame pericárdico. Aorta ascendente de 38 mm, sin cambios. Ateromatosis aórtica y de vasos supraaórticos. Defecto de llene central y dilatación de rama segmentaria basal lateral del lóbulo inferior derecho, compatible con trombo. Sin imágenes sugerentes de infarto pulmonar ni signos de sobrecarga de ventrículo derecho. Persisten los signos de trombosis venosa pericatéter de yugular interna derecha asociado a burbujas de gas, con extensión al aspecto proximal de vena cava superior. Tres catéteres venosos centrales, dos a derecha y uno a izquierda, con extremos distales en vena cava superior. Adenopatía paracardíaca derecha de 6 mm. No se observa lesiones óseas destructivas. Cambios postquirúrgicos de esofago-gastrectomía, con persistencia de la colección líquida heterogénea y drenaje en lecho quirúrgico, sin cambios significativos en su volumen. Realce periférico que sugiere cambios inflamatorios. Drenaje cervical anterior, con extremo distal en mediastino visceral, evidenciando disminución del enfisema de partes blandas de la región cervical. Trayecto de esofagostomía proximal, con extremo supraclavicular izquierdo, sin cambios.

Impresión:
Signos de tromboembolismo pulmonar segmentario de LID, de aspecto reciente, sin signos de sobrecarga de ventrículo derecho. Colección en el mediastino posterior e inferior, en relación en el lecho quirúrgico de aspecto hemático, sin cambios de volumen, con signos inflamatorios periféricos. Persistencia de signos de trombosis pericatéter de vena yugular interna derecha con extensión a cava superior, con signos sugerentes de infección, sin cambios significativos. Resto del estudio sin cambios.